HALLAZGOS: Examen técnicamente adecuado, con buena opacificación de la arteria pulmonar y sus ramas. No se observan defectos de llene en el árbol arterial pulmonar compatibles con trombos. Tronco de la arteria pulmonar de 21 mm de diámetro. Cámaras cardiacas de tamaño conservado, con relación VD/VI < 1. Grandes vasos mediastínicos de calibre y trayecto conservados. No se observan linfonodos mediastínicos mayores de 10 mm. No se observa derrame pleural. Pericardio sin alteraciones. Árbol traqueo-bronquial principal permeable. Leve engrosamiento bronquial difuso. Pulmones sin imágenes de condensación ni nódulos sospechosos. Cambios degenerativos en la columna dorsal. Fractura antigua consolidada del aspecto lateral del 9º arco costal derecho. Primeros arcos costales hipoplásicos. Hernia hiatal por deslizamiento.
IMPRESIÓN: Examen sin evidencias de tromboembolismo pulmonar. Hernia hiatal.